INFORME DE TC DE TÓRAX
HALLAZGOS: Arbol traqueo bronquial permeable. Múltiples nódulos de distribución al azar, de distintos tamaños, los mayores de hasta 13 mm Grandes vasos mediastinicos de calibre y trayecto normal. No se observa derrame pleural ni pericárdico. Corazón de tamaño normal. Adenopatías paratraqueal inferior izquierda de 11 mm, y retrocrural de 12 mm. Adenopatías hiliares izquierdas de 13 y 23 mm. Aplastamiento del cuerpo vertebral T11 . Laminectomía T10-T11. Lesiones escleroticas en cuerpos vertebrales dorsales y esternon.
IMPRESIÓN: Imagenes compatibles con metástasis pulmonares y óseas. Adenopatias mediastínicas e hiliares izquierda.